TOMOGRAFÍA COMPUTADA DE TÓRAX
HALLAZGOS: Arbol tráqueo bronquial principal permeable. Compromiso del bronquio segmentario superior derecho y del posterior por masa pulmonar, la que actualmente mide 26 mm (antes 25 mm). Múltiples nódulos y masas pulmonares, asociado a engrosamiento septal nodular, con predominio hacia el ápice superior derecho, sin cambios significativos con respecto a examen previo. Derrame pleural leve a izquierda, de similar cuantía con respecto a examen previo. Signos de Pleurodesis basal izquierda. Grandes vasos mediastínicos de calibre normal. La aorta ascendente mide 27 mm. y el tronco de la arteria pulmonar mide 23 mm. Corazón de tamaño normal. No se observa linfonodos mediastínicos mayores de 10 mm. Linfoadenopatía axilar derecha de hasta 11 mm., sin cambios significativos con respecto a examen previo. Múltiples lesiones óseas líticas, algunas de ellas con componente esclerótico en la columna vertebral, el esternón, escápulas, cabezas humerales y en los arcos posteriores de la séptima y octavas costillas izquierdas, sin cambios significativos con respecto a examen previo.
IMPRESIÓN DIAGNÓSTICA: Control de cáncer pulmonar en quimioterapia, sin cambios significativos con respecto a examen previo.